TC DE TÓRAX

HALLAZGOS:
Vía aérea central permeable, sin alteraciones. Parénquima pulmonar de volumen y arquitectura conservados. Nódulo en vidrio esmerilado del lóbulo superior derecho de 7 mm (imagen 52). Nódulo subpleural de 4 mm en lóbulo inferior derecho (imagen 167). Nódulo en vidrio esmerilado de 4 mm en lóbulo superior izquierdo (imagen 49). Nódulos de 4 mm en el lóbulo inferior izquierdo (imagen 218, 225). Los nódulos descritos permanecen estables, y no observo nuevos nódulos. Corazón y vasos mediastino de calibre y trayecto normal, no observo adenopatías mediastínicas. Superficies pleurales, pericardio sin alteraciones. No observo lesiones óseas destructivas.

IMPRESIÓN:
Pequeños nódulos pulmonares, que permanecen estables.